Descripción de hallazgos:
Árbol traqueobronquial principal permeable. Parénquima pulmonar con extensa alteración difusa, presentando moderado enfisema, con áreas de destrucción quística en la región posterior de ambos lóbulos inferiores. Opacidades reticulares y quistes subpleurales en ambos campos, asociado a bronquiectasias y bronquiolectasias por tracción, de distribución periférica y comprometiendo de forma preferente lóbulos superiores, lóbulo medio y língula. Aumento de la densidad del parénquima pulmonar en vidrio esmerilado de distribución parcheada en ambos campos. Focos parcheados de condensación con patrón de perilobulillar en campo pulmonar derecho. Aorta torácica de calibre normal. Dilatación del tronco de arteria pulmonar hasta 44 mm. Corazón aumentado de tamaño, dilatación e hipertrofia del VD. Linfoadenopatías hiliares y mediastínicas. Calcificación moderada del arco aórtico.

Impresión diagnóstica:
Extensa alteración difusa del parénquima pulmonar con áreas de destrucción enfisematosa, elementos de fibrosis, componentes de neumonía organizada y posiblemente neumonía descamativa, considerar estudio histológico. Signos de hipertensión pulmonar y sobrecarga del VD.